Hallazgos:
Vía aérea principal permeable. No se observa focos de condensación ni nódulos pulmonares. Banda atelectásica en la língula. No se identificó derrame pleural. Glándula tiroides heterogénea, levemente aumentada de tamaño. Grandes vasos mediastínicos permeables. El tronco arteria pulmonar dilatado, mide 31 mm. Corazón de tamaño normal. No se observa derrame pericárdico. Linfonodos mediastínicos de tamaño normal. Sin lesiones óseas de carácter agresivo.

Impresión:
Sin evidencia de diseminación torácica. Leve dilatación de la arteria pulmonar. Bocio leve.